Descripción de hallazgos: Traqueostomía bien posicionada, secreciones en la tráquea proximal al tubo y en el bronquio fuente derecho, no oclusivas. Leve aumento del neumotórax derecho y disminución del izquierdo, este último actualmente leve. Han aparecido condensaciones bilaterales, que comprometen la periferia del segmento posterior del lóbulo superior derecho y gran parte del lóbulo inferior derecho, también algunas condensaciones pequeñas subpleurales en la língula. Tubo pleural izquierdo con extremo distal subpulmonar en la língula. Líquido pleural laminar bilateral. Linfonodos paratraqueales inferiores derechos de hasta 11 mm. El resto del examen no presenta cambios significativos.
Impresión diagnóstica: Aumento del neumotórax derecho y disminución del izquierdo. Aparición de focos de condensación bilaterales, con mayor compromiso del lóbulo inferior derecho. Resto sin cambios significativos.